TC de tórax

Hallazgos:
Vía aérea central permeable. No han aparecido focos de condensación ni nódulos. Superficies pleurales y pericardio sin alteraciones. Corazón de tamaño normal. Grandes vasos mediastínicos de trayecto y calibre normales. Pequeñas placas de ateroma calcificadas en arco aórtico. Escasa representación de la vena yugular interna izquierda, pudiera ser por secuela de trombosis. No se observa linfonodos mediastínicos aumentados de tamaño. Cambios degenerativos de la columna dorso-lumbar. No se observa lesiones óseas de carácter agresivo. Focos escleróticos en escápula y arco costal derechos, compatibles con focos de enostosis.

Impresión:
Examen sin evidencias de diseminación torácica de primario conocido.